Informe de TC de tórax
Descripción de hallazgos: Vía aérea principal permeable. No se observa focos de condensación ni nódulos pulmonares de morfología sospechosa. Superficie pleural lisa, sin derrame. Grandes vasos mediastínicos permeables y de calibre conservado. Corazón de tamaño normal. Calcificaciones en arterias coronarias. No se observa derrame pericárdico. Linfonodos mediastínicos e hiliares normales. Esqueleto torácico sin lesiones de aspecto agresivo. Signos de gastrectomía parcial, con pequeña herniación del fondo gástrico al tórax. Hernia diafragmática posterior con contenido adiposo. Masa sólida ovalada en mesenterio a izquierda de aproximadamente 7 x 4,5 cm, asociada a algunas adenopatías regionales y retroperitoneales. Pequeña imagen hipodensa de aspecto quístico cortical renal izquierda.
Impresión diagnóstica: Ateromatosis coronaria. Masa sólida mesentérica y adenopatías intraabdominales.